Informe de TC de tórax
Descripción de hallazgos: Árbol traqueobronquial principal permeable. No se identifica imágenes de condensación. En el segmento anterior del lóbulo superior izquierdo se observa nódulo en vidrio esmerilado de 4 mm de diámetro (95), inespecífico. No se observa nódulos de carácter sospechoso. Superficies pleurales y pericardio sin alteraciones. Corazón de tamaño normal. Grandes vasos mediastínicos de calibre y trayecto conservado. No se observa adenopatías mediastínicas. Foco esclerótico en el sexto arco costal derecho, posiblemente foco de enostosis. Lesión insuflante mixta del cuarto arco costal anterior izquierdo, descrita en exámenes previos, que posiblemente corresponda a displasia fibrosa, que no ha variado significativamente de tamaño desde 2017. Pequeño nódulo hipodenso de aspecto quístico cortical renal izquierdo. Pequeño nódulo suprarrenal izquierdo de 12 mm.
Impresión: Lesión costal izquierda que posiblemente corresponda a displasia fibrosa, estable. Pequeño nódulo suprarrenal izquierdo.